Hallazgos:
Árbol tráqueo-bronquial principal permeable. Grandes vasos mediastínicos de trayecto y calibre normal. Pulmones bien insuflados,. Foco de opacidades centrolobulillares en vidrio esmerilado en el segmento posterior del lóbulo superior derecho. . No se observa derrame pleural. No se observa linfonodos mediastínicos aumentados de tamaño. Corazón de tamaño normal.

Impresión:
Imagen compatible con foco de bronquiolitis infecciosa.